TC de tórax
Hallazgos: Arbol traqueobronquial principal permeable. Disminución de volumen de los segmentos apical y posterior y ápico-posterior de ambos lóbulos superiores, asociados a múltiples opacidades, algunas de ellas calcificadas, y una con cavitación central de 10 mm, asociada a dilatación de estructuras bronquiales y pequeñas opacidades perilesionales en árbol en brote. Se observan cuatro nódulos sólidos, uno de ellos con calcificaciones en el segmento superior del lóbulo inferior derecho. Los bronquios segmentarios del lóbulo inferior izquierdo, se encuentran ocupados por material espumoso y tenues opacidades de distribución centrolobulillar en los segmentos basales ¿ impactación de vía aérea pequeña? No se observa derrame pleural. Se obtiene una adecuada opacificación de los vasos mediastínicos, que son de calibre y trayecto habitual. Tronco de arteria pulmonar de calibre normal (2.6 cm). No se observan adenopatías mediastínicas mayores a 10 mm. Corazón de tamaño normal. No se observa derrame pericárdico.
Impresión: Las lesiones descritas en lóbulos superiores impresionan corresponder a reactivación de TBC sobre lesiones retráctiles pre-existentes. Múltiples nódulos del lóbulo inferior derecho que podrían estar en el mismo contexto, que se sugiere controlar.